Hallazgos:
Tráquea y bronquios principales permeables. Nódulos sólidos, menores de 3 mm, sin cambios de tamaño (imágenes 34, 67, 105 y 224). No se han agregado nuevos nódulos pulmonares ni focos de condensación. Superficies pleurales sin alteraciones. Corazón de tamaño normal. Pericardio fino. Grandes vasos mediastínicos de trayecto y calibre normal. No se observan linfonodos aumentados de tamaño. Esqueleto tóracico sin lesiones destructivas.

Impresión diagnóstica:
Pequeños nódulos pulmonares en seguimiento sin cambios.